Informe de TC de tórax

Descripción de hallazgos:
La raíz aórtica de un diámetro 24 mm, la aorta ascendente mide 32 mm. El arco aórtico presenta diámetro de 25 mm en el segmento trasverso. No hay evidencia de disección, ni hematoma mural en la aorta ascendente ni el arco. El origen de los troncos supraaórticos corresponde a innominada como primera rama, carótida izquierda segunda rama, vertebral izquierda tercera rama y por último la subclavia izquierda, los troncos supraaórticos son permeables, sin alteraciones parietales. En la aorta descendente proximal se aprecia la anastomosis proximal, y tubo protésico de aorta toracoabdominal, sin evidencia de seudoaneurisma es ni otras alteraciones, parche para ramas lumbares permeables . En el espacio entre la aorta nativa y la prótesis presenta moderada cantidad de contenido denso, en el espesor de 17 mm, lo que respecto a tomografía precedente (14/10/19) ha aumentado levemente, con aspecto de hematoma. Se aprecia y epiplón ascendido en torno a la prótesis, sin colecciones asociadas. No hay derrame pleural ni pericárdico. Engrosamiento difuso y adherencias de la pleura izquierda. Tráquea y bronquios principales permeables. Extensos fenómenos atelectásicos en lóbulo inferior izquierdo. Fracturas costales izquierdas y resección de cartílagos de aspecto postquirúrgico. Catéter doble lumen yugular izquierdo con extremo insinuado en aurícula derecha. Venas yugulares y subclavias permeables.

Impresión diagnóstica:
Control de recambio de aorta descendente torácica, que muestra contenido denso entre la prótesis y la pared de aorta nativa, con aspecto de hematoma postquirúrgico, ha experimentado una leve expansión respecto a tomografía previa. No se observa seudoaneurisma anastomótico. No se observan colecciones organizadas intratorácicas. Atelectasia y disminución de volumen de pulmón izquierdo.